INFORME DE TC DE TÓRAX

DESCRIPCIÓN DE HALLAZGOS:
Árbol traqueo-bronquial principal permeable, con bronquios principales dilatados y con engrosamiento de su pared. Múltiples cavidades intrapulmonares con nódulos intracavitarias compatibles con micetomas, las cuales no presentan cambios significativos respecto de estudio previo. Focos de condensación y opacidades en vidrio esmerilado de distribución bilateral, algunas con morfología en árbol en brote, las cuales ya estaban presentes en estudio previo. En estudio actual impresionan de menor tamaño. A modo de ejemplo, el foco de condensación basal derecho visualizado en estudio previo, ahora se corresponde solo con una opacidad en vidrio esmerilado. No se observa derrame pleural ni pericárdico. Tampoco se observa neumotórax. Vasos mediastínicos de calibre y trayecto normales. Tronco de la arteria pulmonar de 26 mm de diámetro. Placas parietales calcificadas aórticas. Calcificaciones coronarias. Esófago de calibre aumentado, sin cambios. No se observan linfonodos mediastínicos de tamaño aumentado. No se observa lesiones óseas de aspecto agresivo. Incurvación escoliótica dorsolumbar de convexidad derecha. Espondilosis dorsal.

IMPRESIÓN:
Focos de condensación y nódulos centrolobulillares bilaterales, de menor magnitud respecto de estudio previo. Micetomas bilaterales, similares a tomografía previa. Resto del estudio sin cambios significativos.